TC de tórax

Hallazgos:
Examen técnicamente adecuado con buena opacificación de la arteria pulmonar y sus ramas. No se observan defectos de llene del árbol arterial pulmonar que sugieran trombos. El tronco de la arteria pulmonar mide 22 mm de diámetro. Cámaras cardíacas de tamaño conservado con relación VD/VI menor a uno. Grandes vasos mediastínicos de trayecto sin alteraciones. Ateromatosis cálcica parietal de arterias coronarias y aorta descendente. No se observan linfonodos mediastínicos aumentados de tamaño. Superficies pleurales y pericardio sin alteraciones. Árbol tráqueo-bronquial principal permeable. Pulmones sin imágenes de condensación ni nódulos. Focos de enostosis en vértebras T8 y T9.

Impresión:
Examen sin evidencias de tromboembolismo pulmonar o signos de sobrecarga ventricular derecha. Ateromatosis de arterias coronarias y aorta.